Informe de TC de tórax

Hallazgos:
Aorta torácica de trayecto conservado, con minima ectasia de la aorta ascendente. Restantes segmentos de calibre conservado. Leve a moderada ateromatosis de con placas calcificadas y otras parcialmente calcificadas en el arco aórtico y aorta descendente, con extensión al tronco braquiocefálico, sin determinar estenosis significativa. Medidas de la aorta: Segmento Medida (mm) Anillo valvular aórtico 19 Porción sinusal 31 Unión sino-tubular 29 Aorta ascendente proximal 34 x 37 Aorta ascendente distal 30 Arco aórtico transverso 29 Arco aórtico distal 25 Istmo 24 Aorta descendente 20 Tronco de la arteria pulmonar de calibre normal, mide 21 mm de diámetro. Corazón de tamaño normal. Extensa ateromatosis de arterias coronarias, observando un stent en arteria DA. Linfonodos mediastínicos de tamaño normal. Superficies pleurales y pericardio sin alteraciones. Árbol traqueo-bronquial principal permeable. No se observa imágenes de condensación. Nódulo en vidrio esmerilado de 4 mm en segmento apicoposterior del lóbulo superior izquierdo (imagen 67 SE4). Esqueleto torácico sin lesiones. Aumento de tamaño de la glándula tiroides con gruesa calcificación en lóbulo tiroideo derecho. Quiste de 14 mm en cabeza del páncreas. Cicatrices renales izquierdas.

Impresión:
Mínima ectasia (37 mm) de aorta ascendente. Leve a moderada ateromatosis aórtica y de arterias coronarias. Bocio difuso. Quiste de cabeza del páncreas, de aspecto no agresivo. Cicatrices renales izquierdas.